Tomografía computada de tórax
Hallazgos: Árbol traqueo-bronquial principal permeable, con bronquiectasias por tracción predominantemente hacia los lóbulos inferiores. No se observan nódulos pulmonares de carácter sospechoso. Opacidades reticulares asociado a áreas de vidrio esmerilado, distribuidas en ambos campos pulmonares, predominantemente a derecha, sin un gradiente ápico basal. No se identifica panalización. Presenta patrón en emedrado loco( crazy paving) Superficies pleurales y pericárdica sin alteraciones. Corazón de tamaño normal. Grandes vasos mediastínicos de calibre y trayecto normales, con placas de ateromas calcificadas en el arco aórtico, origen de los vasos supraaórticos y en las arterias coronarias. El tronco de la arteria pulmonar mide 30 mm. Linfonodos mediastínicos aumentados de tamaño, de hasta 12 mm en el grupo paratraqueal inferior izquierdo. Esqueleto torácico sin lesiones traumáticas ni infiltrativas evidentes.
Impresión: Signos de enfermedad pulmonar intersticial difusa, de aspecto crónico sin patrón característico. El aumento de la densidad con patrón crazy paving puede tener etiología inflamatoria-infecciosa Adenopatías mediastínicas de carácter inespecífico. Ateromatosis aortocoronaria.